TC de tórax
Hallazgos: Corazón aumentado de tamaño, abundante calcificación coronaria. No se observa adenopatias mediastínicas, hiliares ni supraclaviculares. La tráquea y la vía aérea central son permeables y de calibre normal. En el segmento lateral basal del lóbulo inferior izquierdo, hay un nódulo de 4 mm. Pequeños nódulos pulmonares calcificados bilaterales.
Impresión: Nódulo indeterminado del lobulo inferior izquierdo. Cardiomegalia, ateromatosis coronaria significativa.